Tomografía computada de tórax
Hallazgos: Árbol tráqueo bronquial principal permeable. Grandes vasos mediastínicos de trayecto y calibre normal. Pulmones bien insuflados, sin imágenes de condensación. Opacidades lineales en el segmento anterior del lóbulo superior derecho, sin cambios significativos respecto a examen previo. Bronquiectasias cilíndricas con imágenes sugerentes de impactación mucosa sin cambios. Pequeños nódulos pulmonares menores de 5 mm sin cambios al comparar con estudio anterior. No se observan linfonodos mediastínicos aumentados de tamaño. No se observa derrame pleural ni neumotórax. Corazón de tamaño normal.
Impresión: Nódulos pulmonares bilaterales de naturaleza indeterminada que no presentan cambios al comparar con estudio anterior. Bronquiectasias bilaterales.